Descripción de hallazgos:
Leve artefacto de movimiento respiratorio. Adecuada opacificación de la arteria pulmonar y sus ramas. Pequeño defecto de llene central en las ramas de los segmentos basal lateral y basal posterior del lóbulo inferior derecho, compatible con trombos. Tronco de la arteria pulmonar mide 25 mm. Cámaras cardíacas de tamaño conservado, con relación VD/VI menor a 1. Aorta de calibre normal, la porción ascendente mide aproximadamente 30 mm y la descendente 25 mm, presenta algunas placas ateromatosas parcialmente calcificadas en su pared. No se observan linfonodos mediastínicos aumentados de tamaño. Superficies pleurales y pericardio sin alteraciones. Árbol tráqueo-bronquial principal permeable. Finas opacidades lineales periféricas en segmentos basales del lóbulo inferior derecho y en lóbulo medio, de aspecto atelectásico. No se observa focos de condensación. Tenues densidades nodulares centrolobulillares pulmonares bilaterales, de predominio en lóbulos superiores. Leve enfisema paraseptal apical bilateral.

Impresión:
Tromboembolismo pulmonar segmentario derecho de aspecto agudo, sin signos de sobrecarga ventricular derecha. Ateromatosis cálcica aórtica. Leve enfisema pulmonar.